HALLAZGOS: Árbol traqueo-bronquial principal permeable. Pulmones adecuadamente insuflados, sin imágenes de condensación ni nódulos sospechosos. Superficies pleurales y pericardio sin alteraciones. Corazón de tamaño normal. Grandes vasos mediastínicos de trayecto y calibre normales. Algunas placas ateromatosas hipodensas en aorta descendente torácica. No se observan linfonodos mediastínicos ni axilares aumentados de tamaño. Esqueleto torácico sin lesiones traumáticas ni destructivas evidentes. Cambios degenerativos multisegmentarios de la columna.
IMPRESIÓN: Examen sin evidencias de diseminación en el tórax. Discreta ateromatosis aórtica.